Hallazgos:
Arbol traqueo-bronquial principal permeable. Parenquima pulmonar sin imágenes de consolidacion ni nódulos. Bandas cicatriciales en ambas bases pulmonares. Grandes vasos mediastínicos de trayecto y calibre conservados. Corazón de tamaño normal. Presencia de múltiples adenopatias mediastínicas, de predominio subcarinales, paraorticas y paraesofágicas de hasta 24 mm de diámetro, agrupados, sin imagenes de necrosis ni compresión de estructuras adyacentes. Adenopatia supraescapular izquierda. Superficies pleurales y pericardicas sin alteraciones. No se observa derrame pleural. Esqueleto torácico conservado.

Impresión:
Multiples adenopatías mediastínicas de predominio subcarinales y paraesofágicas.